Tomografía computada de tórax

Descripción de hallazgos:
Árbol traqueo bronquial principal permeable. En el parénquima pulmonar no observo nódulos ni áreas de condensación. No observo derrame pleural. No observo derrame pericárdico. La aorta torácica se demuestra levemente dilatada en la porción ascendente, donde alcanza un calibre de 4.2 cm, hay calcificación severa del plano de la válvula aórtica, calcificación mínima en la aorta ascendente y calcificación moderada en el arco aórtico cara inferior. Plano adiposo retroesternal preservado, no observo estructuras vasculares mediastínicas ni cámaras cardíacas en contacto directo con la cara posterior del esternón.

Impresión diagnóstica:
Esclerosis severa de la válvula aórtica, dilatación de la aorta ascendente de grado leve. Ateromatosis cálcica del arco moderada.